TC DE TÓRAX

HALLAZGOS:
Traquea y bronquios permeables, de calibre conservado. Leve derrame pleural izquierdo, sin evidente engrosamiento pleural o signos de loculación. Leve ascenso del hemidiafragma izquierdo. Condensación y atelectasia parcial en el lóbulo inferior izquierdo asociado al derrame. Bandas atelectásicas basales derechas, subsegmentarias. Grandes vasos mediastínicos de trayecto y calibre conservado. Corazón de tamaño normal. Leve cantidad de líquido pericárdico. Linfonodos hiliares y mediastínicos de tamaño normal. Vía venosa con extremo en vena cava superior.

IMPRESIÓN:
Leve derrame pleural izquierdo. Opacidades de aspecto atelectásico basal bilateral mayor a izquierda.